Informe de TC de tórax

Hallazgos:
Adecuado contraste de la arteria pulmonar y sus ramas, no se observaron defectos de llenado que sugieran trombos. Tronco de la arteria pulmonar de calibre normal. Corazón de tamaño normal, no se observa derrame pericárdico. Aorta torácica permeable y de calibre normal. No se observa derrame pleural. Nódulo hipodenso tiroideo izquierdo de 13 mm, impronta la pared lateral izquierda de la tráquea. No se observaron adenopatías. Sonda enteral avanzada a abdomen. Catéter central periférico izquierdo con extremo distal insinuado en aurícula derecha. Vía aérea principal permeable. Ha disminuido significativamente el compromiso pulmonar bilateral, actualmente corresponde casi exclusivamente a vidrio esmerilado parcheado en todos los lóbulos, acompañado de algunas bandas parenquimatosas periféricas y basales y pequeños focos de relleno alveolar subpleurales en los segmentos basales posterior y lateral en los lóbulos inferiores. Sin lesiones óseas de carácter agresivo. Foco de enostosis vertebral dorsal bajo.

Impresión:
Sin evidencias de tromboembolismo pulmonar.